INFORME DE TC DE TÓRAX

ANTECEDENTES CLÍNICOS: Obs. TEP. Se observa contraste adecuado de la arteria pulmonar. El tronco de la arteria pulmonar se observa de calibre normal. No se observa defecto de llene sugerente de trombo. Cámaras cardíacas de tamaño normal. Relación ventrículo derecho - ventrículo izquierdo menor a 1. No se observa foco de condensación. No se observa derrame pleural ni neumotórax.

IMPRESIÓN:
Examen negativo para tromboembolismo pulmonar.